Tomografía computada de tórax

Descripción de hallazgos:
Tráquea y bronquios principales permeables. Alteración pulmonar difusa, con fibrosis cortical de predominio en lóbulo medio, língula y lóbulos inferiores, con panalización, la cual ha progresado con respecto a estudios previos, asociado a leve enfisema, y bronquiectasias por tracción. El nódulo adosado de 8 mm en la región subpleural del lóbulo medio, no ha variado. No se han agregado nuevos nódulos. No observo áreas de consolidación. Corazón y vasos del mediastino de características normales. Calcificaciones de la aorta y las coronarias.

Impresión:
Nódulo pulmonar que ha permanecido estable con respecto a estudios previos. Fibrosis con patrón UIP, asociado a leve enfisema, con mínima progresión del componente fibroso, con respecto a exámenes previos. Ateromatosis aórtica y coronaria.